Informe de TC de tórax
Hallazgos: Traquea y bronquios principales permeables y de calibre normal. Numerosos nódulos pulmonares bilaterales, todos presentes en tomografía previa del 15.09.2010 y sin variaciones. El de mayor tamaño se ubica en el lobulo medio y mide 1 cm. Grandes vasos de configuración y calibre normal. Ateromatosis aórtica , troncos supra aórticos y arterias coronarias. Corazón de tamaño normal. No se observa linfonodos hiliares o mediastínicos aumentados de tamaño. Glándulas suprarrenales sin alteración. Lesión focal hepática de 1,2 cm. de diámetro, hipodensa, que puede corresponder a un quiste, sin cambios con respecto a tomografia previa.
Impresión: Nódulos pulmonares bilaterales, de aspecto tomográfica indeterminado, estables en tamaño. Ateromatosis aórtica y de arterias coronarias. Lesión focal hepática de apariencia quistica.